HALLAZGOS: Árbol tráqueo-bronquial principal permeable. No se observa imágenes de condensación ni nódulos sospechosos. Atelectasias subsegmentarias en lóbulo medio y língula. Superficies pleurales y pericardio sin alteraciones. No se observa derrame. Corazón de tamaño normal. Grandes vasos mediastínicos de calibre y trayecto conservado. No se observa linfonodos mediastínicos aumentados de tamaño. Rasgo de fractura en el sexto arco costal derecho, inmediatamente proximal a la unión condrocostal, no desplazado, se asocia a discreto aumento de volumen del plano muscular adyacente. Hemangioma vertebral en D9. No se observa otras lesiones óseas traumáticas ni destructivas. Divertículos de colon descendente, sin signos de complicación.
IMPRESIÓN: Fractura del sexto arco costal derecho, no desplazada. Divertículos de colon, sin signos de complicación.